Tomografía computada de tórax
Descripción de hallazgos: Aorta y arteria pulmonar de calibre y trayecto normales, como variante se ve una arteria subclavia aberrante derecha de curso retroesofágico. Corazón de tamaño normal. No hay derrame pleural ni pericardicos. Adenopatías paracardiaca anterior, de aproximadamente 8 mm, no observo otras adenopatias mediastínicas, hiliares ni supraclaviculares. Traquea y bronquios principales permeables. Opacidades reticulares de distribución periférica, con compromiso tanto en lóbulos superiores como inferiores y relativo respeto de los senos costofrénicos, no hay evidencias de panalización. No observo nódulos pulmonares.
Impresión diagnóstica: Arteria subclavia derecha aberrante. Enfermedad pulmonar difusa, con escasos elementos de fibrosis y patrón de posible UIP.